Hallazgos:
Árbol traqueo-bronquial principal permeable. Opacidades en vidrio esmerilado nodulares centrolobulillares en LSD asociadas a foco de ocupación del espacio aéreo en segmento superior del LII. Algunas áreas de hipoatenuación lobulillar que corresponden a atrapamiento aéreo, principalmente en lóbulos superiores. Opacidades reticulares intralobulillares subpleurales bibasales y en segmento anterior del LSI, asociadas a algunas bronquiectasias por tracción. No se observa panalización. Pequeña imagen quística de del segmento superior del LII. Atelectasia subsegmentaria lingular. Superficies pleurales y pericardio sin alteraciones. Corazón levemente aumentado de tamaño, principalmente a nivel de aurícula izquierda. Grandes vasos mediastínicos de trayecto y calibre normales. Placas ateromatosas calcificadas de pared aórtica y vasos supraaórticos. No se observan linfonodos mediastínicos mayores a 10 mm. Esqueleto torácico sin lesiones traumáticas ni infiltrativas evidentes. Dilatación de la vía biliar intrahepática y extrahepática, sin causa evidente por este método de estudio.

Impresión:
Opacidades centrolobulillares en LSD y foco de ocupación del espacio aéreo del LII, asociado a áreas de atrapamiento aéreo que pueden tener un origen inflamatorio-infeccioso. Se sugiere controlar. Algunos elementos de fibrosis bibasales. Leve cardiomegalia. Dilatación de la vía biliar sin causa evidente por este método de estudio. Ateromatosis aórtica y vasos supraaórticos.